TC de tórax

Hallazgos:
Árbol traqueo-bronquial principal permeable. Retículo, bronquiectasias y bronquiolectasias por tracción y algunos focos de panal, de distribución peribroncovascular y subpleural, bilaterales, mayor a derecha, con predominio en regiones medias y superiores. Imágenes quísticas pulmonares bilaterales, la mayor de éstas se encuentra en LSD y mide 15 mm. Relleno alveolar peribroncovascular en el lóbulo superior derecho. Pequeños nódulos calcificados bilaterales, benignos. No se observa nódulos sospechosos. Atelectasia parcial de segmentos basales del LII. Leves derrames pericárdico y pleural bilateral, mayor a derecha. Corazón de tamaño normal. Placas cálcicas en vasos coronarios. Grandes vasos mediastínicos de trayecto y calibre normales. Ateromatosis cálcica aórtica en todos sus segmentos y de vasos supraaórticos. No se observa linfonodos mediastínicos ni axilares aumentados de tamaño. Esqueleto torácico sin lesiones infiltrativas ni traumáticas evidentes Hernia hiatal por deslizamiento, con estómago y primera porción del duodeno en cavidad torácica, con vólvulo mesenteroaxial parcial del estómago. Pequeños nódulos tiroideos hipodensos.

Impresión:
Enfermedad pulmonar intersticial difusa fibrosante extensa, inconsistente con UIP. Relleno alveolar en el lóbulo superior derecho, que puede ser de origen inflamatorio infeccioso. Atelectasia parcial de LII. Leve derrame pericárdico y pleural bilateral. Ateromatosis aortocoronaria y de vasos supraaórticos. Hernia hiatal.